Descripción de hallazgos: Se logra adecuado contraste a nivel de arteria pulmonar y ramas segmentarias. Defectos de llene compatible con trombo, que compromete las arteria lobares de los segmentos basales superior, posterior y lateral, del LID. Arteria pulmonar a nivel de la bifurcación de calibre normal. Mide 25mm. Cámaras cardiacas de tamaño normal, sin desviación de septo y con relación VD/VI menor a 1. No se observa derrame pericárdico. Árbol tráqueo-bronquial principal permeable. Grandes vasos mediastínicos de trayecto y calibre normal. Pulmones bien insuflados, sin imágenes de condensación ni nódulos. Finas bandas atelectásicas de segmentos superiores de ambos lóbulos inferiores. No se observa derrame pleural. No se observa linfonodos mediastínicos aumentados de tamaño.
Impresión diagnóstica: Signos de tromboembolismo pulmonar segmentario sin signos de sobrecarga derecha. Finas bandas atelectásicas de segmentos superiores de ambos lóbulos inferiores.